Tomografía computada de tórax

Hallazgos:
Tráquea y bronquios principales permeables. Pulmones adecuadamente insuflados, sin imágenes de condensación. Persisten los pequeños nódulos pulmonares sólidos y en vidrio esmerilado bilaterales, sin variaciones significativas. Persiste una opacidad peribronquial en vidrio esmerilado mal delimitada en el lóbulo inferior izquierdo que mide 12 mm y no ha variado significativamente (imagen 156). Superficies pleurales y pericardio sin alteraciones. Corazón de tamaño normal. Grandes vasos mediastínicos normales. Pequeñas placas ateromatosas calcificada en el origen de arteria subclavia izquierda y arco aórtico. No se observan linfonodos mediastínicos aumentados de tamaño. Glándula tiroides aumentada de tamaño en forma difusa con numerosos nódulos tiroideos hipodensos, sin cambios significativos respecto a estudio previo. No se observan lesiones óseas destructivas. Espondillosis dorsal.

Impresión:
Control de nódulos pulmonares sin cambios significativos respecto a estudios previo. Bocio y nódulos tiroideos según lo descrito.